TC de tórax
Hallazgos: Tráquea y bronquios principales permeables. Nódulo de 7 mm de diámetro en el segmento superior del lóbulo inferior derecho (imagen 35). Quiste de paredes finas de 15 mm de diámetro con contenido aéreo en el segmento superior del lóbulo inferior derecho. Corazón de tamaño normal. Aorta y arteria pulmonar de trayecto y calibre normal. Placas calcificadas en el arco aórtico y aorta descendente. Calcificaciones en territorio de arterias coronarias. Pericardio fino.
Impresión diagnóstica: Pequeño nódulo pulmonar sólido de naturaleza indeterminada. Ateromatosis cálcica aórtica y coronaria.